INFORME DE TC DE TÓRAX

DESCRIPCIÓN DE HALLAZGOS:
Árbol traqueo-bronquial principal permeable. Pulmones adecuadamente insuflados, sin imágenes de condensación. Pequeño nódulo sólido de 3 mm subpleural en segmento apical del LSD (imagen 84). Superficies pleurales y pericardio sin alteraciones. Corazón de tamaño normal. Calcificaciones coronarias. Grandes vasos mediastínicos de calibre normal, con elongación y tortuosidad de la aorta descendente. Pequeñas calcificaciones en la raíz aórtica. No se observa linfonodos mediastínicos aumentados de tamaño. Esqueleto torácico sin lesiones traumáticas ni infiltrativas evidentes. Espondilosis dorsal. Tiroides nodular, aumentada de tamaño, especialmente el lóbulo izquierdo, que desplaza la tráquea hacia la derecha.

IMPRESIÓN:
Pequeño nódulo pulmonar del lóbulo superior derecho, de naturaleza indeterminada. Bocio nodular. Ateromatosis aortocoronaria.